TC de tórax
Descripción de hallazgos: Arbol tráqueo bronquial principal permeable. Con el examen se confirma compromiso pulmonar difuso, caracterizado por disminución del volumen pulmonar, presencia de panalización cortical que predomina los lóbulos inferiores, bronquiectasias y bronquiolectasias por tracción, interfases irregulares. En el lóbulo superior derecho hay una opacidad en banda con distorsión del parénquima adyacente y presencia de enfisema paracicatricial. Hay algunos pequeños nódulos inferiores a 5 mm. distribuidos preferentemente en el lóbulo inferior derecho, algunos calcificados que pueden corresponder a granulomas. Esófago torácico moderadamente dilatado. Aorta con algunas calcificaciones parietales. Arteria pulmonar de calibre normal. Corazón de tamaño normal, no hay alteraciones en el pericardio. No observo adenopatías mediastínicas. En forma incidental los cortes de abdomen superior muestran imágenes hiperdensas en el lumen vesicular compatible con cálculo.
Impresión: Enfermedad pulmonar difusa con elementos de fibrosis, y cuyo patrón es compatible con UIP. Colelitiasis. Cambios cicatriciales en el lóbulo superior derecho y múltiples granulomas calcificados ¿secuela TBC?